HALLAZGOS: Se logra adecuado contraste a nivel de arteria pulmonar y sus ramas segmentarias. Se observa defectos de llene endoluminal compatible con trombosis a nivel de la arteria interlobar derecha, rama para el segmento superior derecho, arteria interlobar izquierda y rama superior de la arteria pulmonar izquierda, con extensión a ramas para múltiples segmentos en especial basales, en menor cuantía que en estudio previo. Arteria pulmonar de calibre normal, mide 27mm de diámetro máximo. La relación ventrículo derecho - ventrículo izquierdo es menor a 1, sin desviación del tabique interventricular hacia la izquierda. Aorta toráxica, troncos arteriales supra aorticos y arteria pulmonar de calibre normales y permeables. Corazón de tamaño normal, sin derrame pericardico. Árbol tráqueo-bronquial principal de calibre normal y permeable. Pulmones bien insuflados, sin condensación ni nódulos. No hay derrame pleural ni neumotórax. No se observa linfonodos mediastínicos mayores a 10 mm.
IMPRESIÓN: Hallazgos compatibles con tromboembolismo pulmonar, bilateral, de menor cuantía que examen previo, y sin signos de sobrecarga ventricular derecha.